Tomografía computada de tórax
Hallazgos: Se obtiene adecuada opacificación de la arteria pulmonar y sus ramas subsegmentarias. Tronco de la arteria pulmonar de calibre normal ( 26 mm). Defecto de llenado luminar en la porción más distal de la arteria pulmonar derecha extendiéndose hasta las ramas para el lóbulo medio e inferior y tronco anterior. Además se observa defecto de llenado en el origen de las ramas para los segmentos basales posterior y lateral izquierdos. Corazón de tamaño normal, con relación ventrículo derecho/ventrículo izquierdo menor a 1. Grandes vasos mediastínicos de trayecto y calibre normal. Árbol tráqueo-bronquial principal permeable. Pulmones bien insuflados, sin focos de condensación. Densidades lineales apicales bilaterales de aspecto cicatricial. Dos nódulos subpleurales de 3 y 5 mm en el segmento superior del lóbulo inferior derecho. Bandas densas lingular y basal posterior izquierda de aspecto atelectásicos. No se observa derrame pleural. No se observa linfonodos mediastínicos aumentados de tamaño.
Impresión diagnóstica: Tromboembolia pulmonar sin signos de sobrecarga del VD. Pequeños nódulos pulmonares del lóbulo inferior derecho de naturaleza indeterminada.